Tomografía computada de tórax

Hallazgos:
Examen técnicamente adecuado, con buena opacificación de la arteria pulmonar y sus ramas. No se observan defectos de llene en el árbol arterial pulmonar compatibles con trombos. Tronco de la arteria pulmonar dilatada, mide 36 mm de diámetro. Cámaras cardiacas de tamaño conservado, con relación VD/VI < 1. Leve engrosamiento parietal del VI, la pared septal mide hasta 13 mm. Mínimas calcificaciones en vasos coronarios izquierdos. Aorta torácica ascendente y descendente aumentadas levemente de calibre, presentan un diámetro máximo de 45 mm y 33 mm respectivamente. No se identifican placas ateromatosas significativas. Pequeña adenopatía paratraqueal inferior derecha de 11 mm, inespecífica. No se identifican otros linfonodos mediastínicos mayores de 10 mm. Superficies pleurales y pericardio sin alteraciones. Artefacto movimiento hacia las bases pulmonares. Árbol traqueo-bronquial principal permeable. Pulmones sin imágenes de condensación ni nódulos sospechosos mayores 5 mm. Opacidad nodular poligonal de 5 mm en lóbulo superior izquierdo (imagen 124) que puede corresponder un linfonodo intrapulmonar. Pequeño nódulo pulmonar en lóbulo inferior izquierdo de 4 mm (imagen 200), inespecífico. Esqueleto torácico sin lesiones agresivas evidentes. Cambio degenerativos en columna dorsal.

Impresión diagnóstica:
Examen sin evidencias de tromboembolismo pulmonar. Ateromatosis coronaria. Algunos signos de hipertrofia ventricular izquierda. Leve dilatación y elongación de la aorta torácica. Dilatación del tronco la arteria pulmonar.